Informe de TC de tórax
Hallazgos: Árbol traqueo-bronquial principal permeable. No se observa focos de condensación ni nódulos sospechosos. Focos parcheados de atenuación en vidrio esmerilado, peribroncovasculares y periféricos, bilaterales, especialmente en lóbulo superior derecho y lóbulo medio. Pequeños nódulos pulmonares calcificados bilaterales, benignos. Mínimo engrosamiento septal liso en el lóbulo superior derecho, de aspecto congestivo. Leve a moderado derrame pleural bilateral, asociado a atelectasias subsegmentarias. Corazón levemente aumentado de tamaño. El tronco de la arteria pulmonar mide 32 mm. Restantes vasos mediastínicos de trayecto y calibre normales. Ateromatosis aortocoronaria. No se observa linfonodos mediastínicos aumentados de tamaño. Esqueleto torácico sin lesiones traumáticas ni destructivas evidentes. Catéter venoso central yugular derecho con extremo distal insinuado en aurícula derecha. Signos de edema del tejido adiposo subcutáneo de la pared toracoabdominal.
Impresión: Focos de vidrio esmerilado bilaterales, posiblemente en contexto de proceso inflamatorio infeccioso pulmonar en regresión. Leve a moderado derrame pleural bilateral. Cardiomegalia leve. Ateromatosis aortocoronaria. Leve dilatación del tronco de la arteria pulmonar.